TC de tórax
Descripción de hallazgos: Árbol traqueo bronquial principal permeable. Persisten signos de enfermedad intersticial fibrosa. Al comparar con examen anterior ha disminuido en parte el vidrio esmerilado. Los cambios fibrosos y algunos focos de relleno alveolar peribroncovascular no presentan cambios Persisten pequeños nódulos pulmonares bilaterales, sin cambios significativos con respecto a examen previo. No se observa derrame pleural. No se observa linfonodos mediastínicos mayores de 10 mm. La aorta ascendente mide 37 mm y el tronco de la arteria pulmonar mide 34 mm, sin variaciones significativas con respecto a examen previo. Placas de ateromas calcificadas del arco aórtico, origen de arteria subclavia izquierda. Aorta descendente y de arterias coronarias. Corazón de tamaño normal. No se observa derrame pericárdico. Esqueleto óseo torácico sin lesiones.
Impresión diagnóstica: Enfermedad pulmonar intersticial fibrosa secundaria a colagenopatía que evidencia disminución del vidrio esmerilado al comparar con estudio anterior. Pequeños nódulos pulmonares bilaterales de aspecto inespecífico, sin cambios. Aumento del calibre de la arteria pulmonar. Ateromatosis cálcica aórtica y coronaria.